Hallazgos: Tráquea y bronquios principales permeables de calibre normal. Parénquima pulmonar de estructura normal sin foco de condensación. Nódulos pulmonares solidos, de 2 a 3 mm de diámetro, adosados a la superficie pleural, algunos triangulares, compatibles con linfonodos intrapulmonares. No se observa derrame pleural. Grandes vasos de trayecto y calibre normales. La aorta ascendente mide 34 mm, y la descendente 25 mm. El tronco de la arteria pulmonar mide 27 mm. Corazón de tamaño normal. Pericardio sin alteraciones. Linfonodos mediastínicos hiliares y parietales normales. Calcificaciones parietales de la aorta descendente, y de la aorta abdominal. Signos de espondilosis.
Impresión: Nódulos pulmonares con características sugerentes de linfonodos intrapulmonares. Calcificaciones parietales aórticas.